Tomografía computada de tórax

Hallazgos:
Corazón y vasos mediastínicos de calibre y trayecto normales. Adenopatías en región supraclavicular izquierda de hasta 10 mm, sin cambios significativos. No observo adenopatías hiliares ni mediastínicas. Corazón y vasos mediastínicos de calibre y trayecto conservados. Tráquea y grandes bronquios permeables, pulmones insuflados, persiste un nódulo parcialmente calcificado en el seno costofrénico derecho de 14 mm (imagen 300). No observo nuevas opacidades pulmonares. No hay derrame pleural ni pericárdico. Nódulo densamente calcificado en la grasa epipericárdica izquierda, sin cambios.

Impresión:
Adenopatías en situación supraclavicular izquierda, estables. Nódulo pulmonar benigno del seno costofrénico derecho, sin cambios.